Hallazgos:
Vía aérea principal permeable. Engrosamiento difuso de las paredes bronquiales y algunas secreciones en los bronquios fuentes. No se observa focos de condensación. Han disminuido significativamente las áreas de vidrio esmerilado parcheadas de predominio peribroncovascular de los lóbulos superiores y se ha resuelto el foco de relleno alveolar del lóbulo superior izquierdo, persistiendo sólo tenue vidrio esmerilado residual. Foco de enfisema paraseptal en el lóbulo superior derecho y algunas imágenes aisladas enfisema paraseptal. Nódulo sólido subpleural de 5 mm en el segmento basal lateral del lóbulo inferior izquierdo, posiblemente linfonodo intrapulmonar, sin cambios. No se observa nódulos de morfología sospechosa. No se observa derrame pleural. Grandes vasos mediastínicos de calibre normal, con calcificaciones parietales en la aorta. Corazón de tamaño normal. No se observa derrame pericárdico. No se identifica adenopatías. Nódulos hipodensos tiroideos izquierdos. No se observa lesiones óseas traumáticas o destructivas. Disminución difusa de densidad hepática.

Impresión diagnóstica:
Significativa disminución del vidrio esmerilado parcheado bilateral. Ateromatosis aórtica. Nódulos tiroideos izquierdos. Esteatosis hepática difusa.